TC de tórax

Descripción de hallazgos:
Tráquea y bronquios principales permeables. Se observa focos de relleno alveolar en situación periférica en el lóbulo inferior derecho compatibles con focos de contusión pulmonar. Bandas atelectásicas subsegmentarias bibasales. Neumotórax derecho de leve a moderada cuantía. Leve derrame pleural a derecha. Fracturas costales desplazadas desde el cuarto al décimo arcos costales derechos. Aorta y ramas principales permeables. Aorta ascendente dilatada (47 mm). No se observa linfonodos mediastínicos mayores de 10 mm de diámetro. Corazón de tamaño conservado. No se observa derrame pericárdico. Pequeño enfisema de las partes blandas intercostales derechas.

Impresión diagnóstica:
Fracturas costales múltiples desde el cuarto al décimo arcos costales derechos asociadas a focos de contusión pulmonar en el lóbulo inferior derecho, neumotórax y leve derrame pleural ipsilateral.